INFORME DE TC DE TÓRAX

HALLAZGOS:
Árbol traqueo-bronquial principal permeable. Pulmones adecuadamente insuflados, sin imágenes de condensación ni nódulos. Tenues opacidades en vidrio esmerilado en de los segmentos basales posteriores de ambos lóbulos inferiores que probablemente están en contexto de hipoinsuflación. Superficies pleurales y pericardio sin alteraciones. Corazón de tamaño normal. Grandes vasos mediastínicos de trayecto y calibre normales. Se observan realces patológicos a nivel intra y extra torácico en los segmentos evaluados. No se observan linfonodos mediastínicos aumentados de tamaño. Esqueleto torácico sin lesiones.

IMPRESIÓN:
Examen sin hallazgos patológicos.